TC DE TÓRAX
DESCRIPCIÓN DE HALLAZGOS: Corazón aumentado de tamaño, especialmente de las aurículas y el VI. Disminución de grosor de la pared septal. La aurícula izquierda en cuatro cámaras medida en sístole ventricular, presenta un área de 26 cm2, con un volumen de 95 ml. La vena pulmonar superior izquierda mide 10 x 12 mm y presenta su primera rama a 7 mm del origen. Le vena pulmonar inferior izquierda mide 11 x 13 mm de diámetro y presenta su primera rama a 8 mm del origen. La vena pulmonar superior derecha mide 14 x 16 mm con su primera rama a 11 mm del origen. La vena pulmonar inferior derecha mide 16 x 18 mm, con su primera rama a 6 mm del origen. No se identifican defectos de llene sugerentes de trombos intra-cavitarios.. Marcapasos con electrodos a nivel de la orejuela y región apical del ventrículo a derecha y pared lateral del ventrículo izquierdo via seno coronario. Las medidas de la raíz aortica son las siguientes: Anillo valvular: 20 mm Región sinusal: 27 mm Unión sino-tubular: 23 mm Aorta ascendente: 30 mm El tronco de la arteria pulmonar mide 30 mm. Pequeños focos de relleno alveolar a nivel del segmento anterior del LSI, posterior del LSD y superior del LID.
IMPRESIÓN: Cardiomegalia. Pequeños focos de relleno alveolar bilaterales, que impresiona de origen inflamatorio-infeccioso.